TOMOGRAFÍA COMPUTADA DE TÓRAX
HALLAZGOS: Tráquea y bronquios principales permeables. Bronquiectasias en lóbulo medio y fenómenos de impactación mucosa en lóbulo medio, língula y lóbulo inferior izquierdo, sin variaciones. No se observa imágenes de condensación. Pequeños nódulos pulmonares bilaterales menores de 4 mm, sin cambios. No se observa derrame pleural ni neumotórax. Grandes vasos mediastínicos de trayecto y calibre conservados. Corazón de tamaño normal. Linfonodos mediastínicos de tamaño normal. Reservorio de quimioterapia en pared torácica anterior derecha con catéter con extremo en vena cava superior.
IMPRESIÓN: Pequeños nódulos pulmonares bilaterales de naturaleza indeterminada, sin cambios. Signos de enfermedad de la vía aérea.